TC de tórax

Descripción de hallazgos:
Los nódulos pulmonares visualizados en estudio previo, en el lóbulo superior e inferior derecho no presentan variaciones. No han aparecido otros nódulos. Superficies pleurales normales. Grandes vasos de configuración y calibre conservado. Ateromatosis aórtica. Corazón de tamaño normal. No se observa linfonodos hiliares o mediastínicos aumentados de tamaño. Glándulas supra renales normales.

Impresión:
Control nódulos pulmonares sin cambios al comparar con estudios previos.